Hallazgos: Árbol traqueo-bronquial principal permeable. Pulmones adecuadamente insuflados, sin imágenes de condensación ni nódulos sospechosos. Extensas áreas parcheadas de vidrio esmerilado de aspecto redondeado en todos los lóbulos, de predominio periférico. Pequeño foco de condensación en el segmento basal posterior del LID con area de aumento de la densidad en vidrio esmerilado adyacente Superficies pleurales y pericardio sin alteraciones. Corazón de tamaño normal. Grandes vasos mediastínicos de trayecto y calibre normales. No se identifican linfonodos mediastínicos mayores 10 mm. Esqueleto torácico sin lesiones de aspecto agresivo.
Impresión: Los hallazgos descritos son típicos para neumopatía COVID-19.